TC de tórax
Antecedentes: Neoplasia de colon en control. Se compara con tomografía del 3 de enero de 2018.
Hallazgos: Tráquea y bronquios permeables. Los nódulos pulmonares descritos previamente persisten sin variaciones importantes de tamaño, sin embargo han aparecido numerosos nódulos pulmonares pequeños de forma difusa y bilateral, que miden 5 mm o menos, compatibles con metástasis. No se observan focos de condensación o derrame pleural. Arteria pulmonar de calibre conservado. Aorta torácica trayecto y calibre normal. No se observan adenopatías mediastínicas. Persiste un ganglio hiliar izquierdo levemente aumentado de tamaño, de 8 mm. No se observan adenopatías cervicales inferiores y/o axilares. Catéter venoso con extremo en vena cava superior. Estructura ósea sin lesiones destructivas. Herniación discal en T12, sin aumento de partes blandas asociado.
Impresión diagnóstica: Aumento significativo del número de lesiones pulmonares metastásicas bilaterales.